TC de tórax

Hallazgos:
Árbol traqueo-bronquial principal permeable. Tubo endotraqueal con extremo distal insinuado bronquio derecho. Múltiples nódulos de distribución aleatoria de distintos tamaños, asociado a algunos nódulos de distribución centrolobulillar, algunas de ellos de ellos cavitado en lóbulo superior derecho de hasta 8 mm. Bandas atelectásicas subsegmentarias en ambas bases pulmonares. Derrame pleural bilateral, laminar izquierda. A derecha es moderado y se asocia a engrosamiento e hiperrealce pleural difuso y a signos de loculación. Corazón de tamaño normal. Leve cantidad de líquido pericárdico. Grandes vasos mediastínicos de trayecto y calibre normales. Adenopatías hiliares derechas de hasta 8 mm. Adenopatías mediastínicas, de hasta 12 mm en el eje menor en localización subcarinal. Esqueleto torácico sin lesiones.

Impresión:
Hallazgos compatibles con tuberculosis primaria con signos de actividad y de diseminación hematógena. Empiema pleural derecho. Leve derrame pleural izquierdo. Tubo endotraqueal en situación baja, insinuado en bronquio derecho.